Informe de TC de tórax
Hallazgos: Tráquea y bronquios principales permeables. Pulmones sin imágenes de condensación. No han aparecido nódulos pulmonares. Superficies pleurales y pericardio sin alteraciones. Corazón de tamaño normal. Grandes vasos mediastínicos de calibre y trayecto conservados. No se observan adenopatías mediastínicas. Esqueleto torácico sin lesiones de aspecto agresivo. Pequeño nódulo hipodenso tiroideo en el lóbulo izquierdo, sin cambios.
Impresión: Examen sin evidencias de diseminación torácica de primario conocido.